Hallazgos: Dilatación aneurismática de la aorta ascendente proximal, de morfología fusiforme, que alcanza los 50 mm de calibre y se extiende desde la unión sino-tubular hasta el cayado aórtico proximal, con una longitud estimada de 47 mm. El resto de la aorta torácica es de calibre y trayecto conservado en todos sus segmentos. Leve ateromatosis aórtica parcialmente calcificada, con una placa levemente irregular, de 4 mm de grosor en el cayado. Medidas de la aorta: Segmento Medida (mm) Anillo valvular aórtico 30 x 24 Porción sinusal 34 x 34 x 35 Unión sino-tubular 30 x 33 Aorta ascendente proximal 51 x 47 Aorta ascendente distal 31 x 30 Arco aórtico transverso 27 x 26 Arco aórtico distal 26 x 24 Istmo 25 x 26 Aorta descendente 28 x 27 Aorta infradiafragmática 21 x 20 Aorta a la altura del tronco celíaco 22 x 21 Aorta a la altura de la arteria mesentérica superior 20 x 21 Aorta a la altura de las arterias renales 18 x 17 Aorta infrarrenal 17 x 17 Tronco de la arteria pulmonar de 21 mm de diámetro. Persiste leve dilatación de arterias bronquiales provenientes desde arco aórtico y aorta descendente, hasta 3 mm. Corazón de tamaño normal. Linfonodos mediastínicos de tamaño normal. Superficies pleurales y pericardio sin alteraciones. Árbol traqueo-bronquial principal permeable. No se identifican imágenes de condensación. Bandas parenquimatosas asociadas a bronquiectasias por tracción en los segmentos apicales, LM y segmento basal posterior y lateral del LII, de aspecto cicatricial, asociado a patrón de atenuación en mosaico. Esqueleto torácico sin lesiones. Lesión de estirpe lipomatosa en el espesor del músculo dorsal ancho izquierdo, sin cambios.
Impresión: Aneurisma de la aorta ascendente que compromete la región tubular, sin signos de complicación actual ni cambios significativos respecto a estudio previo. Dilatación de arterias bronquiales. Cambios de aspecto secuelar pleuropulmonares bilaterales y signos sugerentes de bronquiolitis constrictiva.. Lesión de estirpe lipomatosa en el espesor del músculo dorsal ancho izquierdo, posiblemente lipoma, sin cambios.